Informe de TC de tórax
Hallazgos: Volúmenes pulmonares conservados. No se observa imágenes de condensación, nódulos ni masas. No hay derrame pleural ni neumotórax. Arbol tráqueo bronquial permeable. Grandes vasos del mediastino de calibre normal, permeable. Corazón de tamaño normal, sin derrame pericárdico. No observo linfonodos mediastínicos mayores de 10 mm.
Impresión diagnóstica: Examen dentro de límites normales.